Informe de TC de tórax
Hallazgos: Artefactos de movimiento que limitan la evaluación. El territorio vascular pulmonar es evaluable hasta nivel segmentario. No se observan evidentes defectos de llene en el territorio vascular pulmonar en este control. El tronco arterial pulmonar es de calibre normal. Corazón con aumento de tamaño de cavidades izquierdas. No se observan trombos intracavitarios. Aorta torácica y troncos supraaórticos sin cambios. No se observan linfonodos hiliares o mediastínicos aumentados de tamaño. Tráquea y bronquios permeables, de calibre normal. No se observan focos de condensación o derrame pleural. Glándula tiroidea aumentada de tamaño y con nódulos en su espesor. Lesión focal hepática de 15 mm como hallazgo incidental.
Impresión diagnóstica: Examen sin evidencia tromboembolismo pulmonar actual. Cardiomegalia.